Informe de TC de tórax
Hallazgos: Se logra adecuado contraste a nivel de arteria pulmonar y sus ramas segmentarias. No se identifican defectos de llene endoluminales compatibles con trombos. Arteria pulmonar de calibre normal, mide hasta 24 mm de diámetro máximo. La relación ventrículo derecho - ventrículo izquierdo es menor a 1 y no se observa desviación del tabique interventricular hacia la izquierda. Aorta toráxica, troncos arteriales supra aorticos y arteria pulmonar de calibre normales y permeables. Corazón de tamaño normal, sin derrame pericardico. Árbol tráqueo-bronquial principal de calibre normal y permeable. Nódulos centrolobulillares en configuración en árbol en brote, fundamentalmente en el lóbulo medio, en el segmento inferior del lóbulo superior derecho y medial basal del lóbulo inferior derecho. Nódulos de de 7 y 5 mm en el segmento lateral del lobulo medio y otro de 9 mm en el segmento posterior del lobulo superior derecho. No hay derrame pleural ni neumotórax. No se observa linfonodos mediastínicos mayores a 10 mm.
Impresión: Examen negativo para tromboembolismo pulmonar actual. La configuración de los nódulos centrolobulillares en árbol en brote sugiere un proceso infeccioso, considerar etiología TBC. Nódulos pulmonares de naturaleza indeterminada.